Tomografía computada de tórax
Hallazgos: Imagen hipodensa excéntrica en el lumen de la vena cava superior con aspecto de trombo. Cámaras cardíacas de similar tamaño. No se observa trombos intracavitarios. La imagen sacular retroaórtica con contenido de contraste, compatible con pseudoaneurisma, persiste de similar tamaño y morfología, mide 46 x 13 mm. Leve a moderado derrame pericárdico, con leve aumento de tamaño de los bolsillo del mediastino anterior y superior. No se observa colecciones delimitadas. El pequeño hematoma mediastínico paracardíaco izquierdo ha disminuido de tamaño y densidad, mide 25 mm versus 31 en examen previo. Leve derrame pleural izquierdo, con densidad de agua, de similar cuantía. No se observa derrame pleural a derecha. No se observa neumotórax. Se ha resuelto el trayecto fistuloso derecho descrito previamente. No se observa signos de sangrado activo. Atelectasia del lóbulo inferior izquierdo, sin cambios. Vía aérea principal permeable. Discreto engrosamiento septal liso en el lóbulo superior izquierdo. Marcapasos sin cambios de posición. Sonda enteral avanzada a abdomen. Esternotomía continuos, sin signos de dehiscencia. Fracturas costales anteriores izquierdas casi en la unión condrocostal, sin desplazamiento significativo. Drenaje pleural izquierdo basal posterior. Catéter central izquierdo con extremo distal en vena cava superior. Se han resuelto los signos de edema de la pared toracoabdominal.